TC de tórax

Descripción de hallazgos:
Las raíces aórticas de morfología tricúspide, con engrosamiento y calcificación difusa de los velos, el área de apertura se estimo en aproximadamente 9 mm2. Los diámetros de la raíz aórtica son: Anillo: 22x 20 mm. Signos de Valsalva: 29 mm. Unión sino-tubular: 24 mm. Aorta ascendente 32 mm. Se calculo el score de calcio de la válvula aórtica en aproximadamente 742 UA. El arco aórtico y la aorta descendente se ven moderadamente calcificadas, sin placas ulceradas de calibre normales. Arteria pulmonar de calibre normal. Corazón levemente aumentado de tamaño, con hipertrofia de las paredes del ventrículo izquierdo y dilatación de la aurícula izquierda, calcificación del anillo valvular mitral. Calcificación coronaria difusa. Traquea y bronquios principales permeables. Pulmones poco insuflados, con alteración difusa caracterizada por finas opacidades reticulares de distribución preferente periférica y basal. En el seno costofrénico derecho hay un nódulo densamente calcificado de 8 mm. Adenopatía calcificada subcarinal en el mediastino. Las imágenes del abdomen superior muestran quistes renales múltiples y los troncos supraaórticos se ven permeables, de origen habitual en el arco aórtico.

Impresión diagnóstica:
Control de estenosis aórtica severa. Hipertrofia del ventrículo izquierdo, dilatación de la aurícula izquierda. Ateromatosis de la aorta torácica, especialmente de arco y segmento descendente. Compromiso pulmonar difuso, con patrón de fibrosis cortical no consistente con UIP, que de acuerdo a antecedentes podría estar vinculado al habito tabaquico.